Tomografía computada de tórax
Hallazgos: Vía aérea principal permeable. Ascenso del hemidiafragma derecho. No se observa focos de condensación. Atelectasias segmentarias bibasales. Trazas de enfisema centrolobulillar. Nódulo paracisural derecho, ovalado, con aspecto de linfonodo intrapulmonar. No se observa nódulos pulmonares sospechosos. Leve derrame pleural derecho, con densidad de agua, sin signos de loculación, con espesor máximo de 15 mm medido en bolsillo ubicado a nivel del segmento superior del lóbulo inferior derecho, presenta leve realce de las hojas pleurales. No se observa neumotórax. Grandes vasos mediastínicos permeables y de calibre normal. Corazón de tamaño normal, no se observa derrame pericárdico. Calcificaciones en arterias coronarias. Adenopatía paracardíaca derecha de 13 mm. Algunos pequeños linfonodos intercostales derechos inferiores de hasta 6 mm. No se observa lesiones óseas destructivas.
Impresión diagnóstica: Leve derrame pleural derecho, no tabicado. Adenopatía paracardíaca derecha. Ateromatosis coronaria. Mínimo enfisema pulmonar.